Informe de TC de tórax

Descripción de hallazgos:
Examen técnicamente adecuado, con opacificación apropiada de la arteria pulmonar y sus ramas. No se observan defectos de llenado en la circulación arterial pulmonar compatibles con trombos. Tronco de la arteria pulmonar mide 28 mm de diámetro. Cámaras cardiacas de tamaño conservado, con relación VD/VI < 1. No se observa derrame pericárdico. Aorta calibre normal, con ateromatosis de escasa cuantía. Árbol traqueo-bronquial principal permeable. Ha aumentado el compromiso pulmonar, con focos de condensación en áreas previamente afectadas por vidrio esmerilado, así como aparición de nuevas opacidades en ambos campos pulmonares. Actualmente hay mayor compromiso de lóbulos inferiores, los que presentan disminución de volumen, observando focos de condensación peribroncovasculares y algunas densidades arciformes, que se acompaña de dilatación bronquial y leve distorsión de la arquitectura pulmonar. También han aparecido atelectasias subsegmentarias bibasales posteriores, mayores a derecha. No se observa derrame pleural ni neumotórax. No se observan linfonodos mediastínicos aumentados de tamaño. Esqueleto torácico sin lesiones de aspecto agresivo.

Impresión diagnóstica:
Examen sin evidencias de tromboembolismo pulmonar. Progresión de neumonía multifocal con patrón típico para COVID-19, con aparición de nuevas lesiones, focos de condensación y atelectasia en los lóbulos inferiores. Resto del estudio sin cambios significativos.